Tomografía computada de tórax
Descripción de hallazgos: Pulmones poco insuflados. Tráquea y bronquios principales permeables, sin secreciones. Engrosamiento bronquial, mayor en lóbulos inferiores. Extenso vidrio esmerilado difuso, bilateral, con un predominio superior. En la regiones inferiores adquiere un patrón en mosaico, sin claro atrapamiento aéreo. Existe asociado, imágenes de retículo intralobulillar de distribución periférica, anterior y de las bases pulmonares. Escasas imágenes de dilatación bronquial periférica en las regiones posteriores. Nódulo yuxtacisural redondeado de 5 mm en la cisura mayor derecha (imagen 118). Otro nódulo con base pleural en el segmento lateral del lóbulo medio de 8 mm (imagen 133) No se observa derrame pleural. Pequeña calcificación de la pleura anterior del lóbulo medio. Arteria pulmonar mide 30 mm a nivel del tronco, con relación Aorta / AP = 1. Arteria carótida común emerge de tronco arterial braquiocefálico como variante anatómica. Corazón con discreto aumento de la AI, mide 41 mm en diámetro AP. Linfonodos paraesofágicas, paraaórticas y paratraqueales derechas de hasta 9 mm. Espondilosis multisegmentaria de la columna dorsal.
Impresión diagnóstica: Enfermedad pulmonar intersticial con predominio de retículo y vidrio esmerilado inconsistente con UIP. Plantea el diagnóstico diferencial con neumonitis por hipersensibilidad y NSIP. Nódulos yuxtapleurales de aspecto benigno. Se sugiere considerar estudio histológico.